Hallazgos: Tráquea y bronquios principales permeables, de calibre normal. Traqueocele póstero lateral derecho. Parénquima pulmonar de estructura normal sin focos de condensación. Numerosos nódulos pulmonares en todos los segmentos de ambos pulmones, el mayor de 15mm en el segmento basal lateral del lóbulo inferior derecho. No se observa derrame pleural. Grandes vasos de trayecto normal. Corazón de tamaño normal. Pericardio sin alteraciones. Linfonodos mediastínicos, hiliares y parietales normales. Nódulo suprarrenal derecho de 23mm y -4 UH de densidad. Nódulos de Schmörl en cuerpos vertebrales dorsales.
Impresión: Múltiples nódulos pulmonares de aspecto metastásico. Adenoma suprarrenal derecho.